Hallazgos:
Tráquea y bronquios fuentes de trayecto y calibre normales. Volúmenes pulmonares conservados, sin imágenes de opacidades en vidrio esmerilado, nódulos ni focos de condensación. Adenopatías hiliares bilaterales, de hasta 13 mm. También se observa numerosos linfonodos en mediastino, que no sobrepasan los 10 mm. Corazón y grandes vasos de aspecto tomográfico habitual. No hay signos de derrame pericárdico. Esófago en posición habitual, de calibre normal. No hay signos de derrame pleural ni neumotórax. El estudio en ventana ósea no demuestra alteraciones.

Impresión:
Adenopatías hiliares bilaterales y linfonodos mediastínicos, de aspecto inespecifico.